ANTECEDENTES: Antecedentes de covid 19.
HALLAZGOS: Adecuada opacificación de la arteria pulmonar y sus ramas principales, no identificando defectos de llene sugerentes de tromboembolismo pulmonar. Corazón de tamaño normal, con adecuada relación de las cámaras ventriculares. Relación VD / VI menor de 1. No identifico trombos intracavitarios. Tronco de la arteria pulmonar de calibre normal, mide 26 mm. Vía aérea central principal permeable. No identifico focos de condensación ni opacidades en vidrio esmerilado significativas. Pericardio fino, sin derrame. No se observa derrame pleural. Linfonodos mediastínicos menores de 10 mm. Esqueleto torácico sin lesiones agresivas.
IMPRESIÓN DIAGNÓSTICA: Estudio sin evidencia de tromboembolismo pulmonar ni neumonía multifocal.